Informe de TC de tórax
Hallazgos: Árbol tráqueo-bronquial principal permeable. Grandes vasos mediastínicos de trayecto y calibre normal. Parénquima pulmonar con focos de condensación de ambos lóbulos inferiores, asociado a derrame pleural bilateral de escasa cuantia. Disminución de volumen de lóbulos inferiores secundario a atelectasia pasiva. No se observa linfonodos mediastínicos aumentados de tamaño. Corazón de tamaño normal.
Impresión: Focos de condensación y atelectasia de ambos lóbulos inferiores asociado a derrame pleural leve.